Descripción de hallazgos:
Examen técnicamente adecuado, con buena opacificación de la arteria pulmonar y sus ramas. Defecto de llene central en rama subsegmentaria anterior del lóbulo superior izquierdo, compatible con trombo. El tronco de la arteria pulmonar mide 32 mm de diámetro. Corazón con dilatación de la aurícula derecha, con relación VD/VI < 1. Derrame pericárdico laminar, menor a estudio previo, con mínimo neumopericardio. Calcificaciones coronarias. Prótesis valvular aórtica in situ, no se observa colecciones periprotésicas. Se identifican dos defectos de llene hipodensos en relación a la pared lateral de la aurícula derecha, que miden 13 x 16 mm y 23 x 26 mm en sus ejes mayores. Ateromatosis calcificada aórtica y de vasos supraaórticos. Catéter central periférico izquierdo con extremo distal en vena innominada. Tráquea y bronquios principales permeables, con algunas secreciones traqueales en su tercio medio. No se han desarrollado focos de condensación. Finas bandas atelectásicas subsegmentarias en la língula y atelectasia parcial del lóbulo inferior derecho. Persiste derrame pleural moderado derecho, de densidad líquida, actualmente con signos de loculación. No han aparecido linfonodos mediastínicos mayores a 10 mm. Nódulo tiroideo hipodenso izquierdo, sin cambios. Cambios postquirúrgicos en la pared torácica anterior, con alambres de esternotomía continuos, actualmente sin separación de los segmentos óseos esternales ni osteólisis. Se han instalado tres tubos de drenaje que ingresan a nivel subxifoideo, con extremos distales subpulmonar anterior derecho (1) y en mediastino anterior (2). Leve cantidad líquido en el mediastino anterior, con algunas burbujas de gas, sin delimitar colecciones. Enfisema de las partes blandas preesternales, asociado a líquido laminar adyacente, sin colecciones.

Impresión diagnóstica:
Tromboembolismo pulmonar agudo subsegmentario izquierdo, sin signos de sobrecarga de cavidades derechas. Defectos de llenado (2) en la aurícula derecha, sugerentes de trombos. Signos de hipertensión pulmonar. Dilatación de la aurícula derecha. Moderado derrame pleural derecho loculado. Leve cantidad de líquido mediastínico anterior y pericárdico y mínimo neumomediastino, sin colecciones. Resto sin cambios significativos.